TC de tórax

Hallazgos:
Examen técnicamente adecuado, con buena opacificación de la arteria pulmonar y sus ramas. No se observan defectos de llene en el árbol arterial pulmonar compatibles con trombos. Corazón aumentado de tamaño, con relación VD/VI < 1. Ateromatosis coronaria. No se observa derrame pericárdico. Grandes vasos mediastínicos de calibre normal. El tronco de la arteria pulmonar mide 28 mm. Ateromatosis aórtica y de vasos supraaórticos. No se observan adenopatías. Leve derrame pleural bilateral, mayor a derecha. Vía aérea principal permeable. Enfisema paraseptal leve y trazas de enfisema centroacinar. En el segmento apical del lóbulo superior derecho se aprecian opacidades en vidrio esmerilado periféricos y peribroncovasculares, algunos redondeados, junto con pequeños focos de condensación, uno de ellos con distribución en “halo reverso”. Atelectasias subsegmentarias en ambas bases pulmonares. Leve engrosamiento septal apical bilateral. Esqueleto torácico sin lesiones de características agresivas. Alambres de esternotomía. Leve dilatación esofágica en el tercio medio, inespecífica. Incidentalmente se identifican fracturas antiguas de los cuerpos vertebrales C5 y C6. Asimetría renal, con signos de nefropatía crónica a derecha.

Impresión:
Examen sin evidencia de tromboembolismo pulmonar. Ocupación del espacio aéreo en el lóbulo superior derecho con características que pueden estar en contexto de infección por COVID-19.Se sugiere controlar. Leve derrame pleural bilateral, mayor a derecha. Atelectasias subsegmentarias bilaterales. Leve enfisema pulmonar. Cardiomegalia. Ateromatosis aortocoronaria y de vasos supraaórticos.